TC DE TÓRAX
HALLAZGOS: Árbol tráqueo-bronquial principal permeable. Grandes vasos mediastínicos de trayecto y calibre normal. Pulmones bien insuflados, sin sombras de condensación ni nódulos. Densidades en banda y nodulares de aspecto cicatricial en segmento apico-posterior izquierdo. No se observa derrame pleural. No se observa linfonodos mediastínicos aumentados de tamaño. Corazón de tamaño normal. Calcificaciones en ambas glándulas suprarrenales.
IMPRESIÓN DIAGNÓSTICA: Imagen cicatricial apico-posterior izquierda.